TC de tórax
Hallazgos: Traquea y bronquios principales permeables. Opacidades reticulares periféricas bilaterales, de predominio en lóbulos inferiores, asociadas a escasas bronquioloectasias por tracción y áreas en vidrio esmerilado parchado bibasales. Enfisema paraseptal en ambos lóbulos superiores. No observo condensación ni nódulos pulmonares. Superficies pleurales lisas. Corazón de tamaño normal. Pericardio sin alteraciones. Grandes vasos mediastínicos de calibre conservado. El tronco de la arteria pulmonar mide 25 mm. Algunas placas de ateroma calcificadas en aorta torácica. Linfonodo subaórtico aumentado de tamaño, mide 10 mm. Vesícula distendida, con múltiples cálculos en su interior. Esófago de calibre normal.
Impresión: Signos de enfermedad pulmonar intersticial con patrón sugerente de NSIP. Leve enfisema pulmonar. Ateroesclerosis aórtica. Colelitiasis.